Informe de TC de tórax

Descripción de hallazgos:
Árbol traqueo-bronquial principal permeable. Leve engrosamiento de las paredes bronquiales. Pequeñas atelectasias subsegmentarias basales posteriores bilaterales. No se identifica imágenes de condensación ni nódulos sospechosos. Superficies pleurales y pericardio sin alteraciones. Grandes vasos mediastínicos de trayecto y calibre normales. No se identifica linfonodos mediastínicos aumentados de tamaño. Linfonodo hiliar izquierdo de 11 mm, inespecífico. Placas y tornillos estabilizando fractura antigua de la clavícula derecha, no se evidencia otras lesiones óseas traumáticas ni destructivas. Nódulos tiroideos hipodensos bilaterales de hasta 9 mm.

Impresión:
Pequeños nódulos tiroideos.